Informe de TC de tórax

Hallazgos:
Árbol tráqueo bronquial principal permeable. Leve dilatación bronquial basal bilateral. Aumento atenuación en vidrio esmerilado bilateral mayor en la regiones medias y superiores. Se observa imágenes bilaterales en mosaico, cuyas áreas de baja atenuación persisten de densidad prácticamente similar en fase espirativa, lo que traduce atrapamiento aéreo. No se observa foco de condensación ni nódulos de carácter sospechoso. Superficies pleurales y pericardio sin alteraciones. Corazón de tamaño normal. Aorta torácica de trayecto y calibre conservado. Aumento de calibre del tronco de la arteria pulmonar, mide 31 mm. No se observa linfonodos aumentados de tamaño. Esqueleto torácico sin lesiones infiltrativas evidentes.

Impresión:
Opacidades en vidrio esmerilado bilateral y signos de atrapamiento aéreo que sugiere una neumonitis por hipersensibilidad subaguda.